HALLAZGOS: La arteria pulmonar y sus ramas presentan adecuada opacificación tras la administración de medio de contraste. Se identifica defectos de llenado que ocupan parcialmente el lumen de las ramas segmentarias para el lóbulo superior y segmentos basales posterior y lateral del pulmón derecho. El tronco de la arteria pulmonar mide 33 mm de diámetro. La relación ventrículo derecho-izquierdo es mayor a uno. Corazón de tamaño aumentado. Mínimo derrame pericárdico. Atelectasia global de ambos lóbulos inferiores. Opacidades de relleno alveolar, áreas de vidrio esmerilado, presencia de septos engrosados y nódulos centrolobulillares de ambos lóbulos superiores. Derrame pleural bilateral de carácter moderado a severo.
IMPRESIÓN: TEP de grado intermedio de ramas de lóbulo superior y segmentos basales posterior y lateral de pulmón derecho. Signos de hipertensión pulmonar y sobrecarga ventricular derecha. Atelectasia global de lóbulos inferiores. Signos de edema pulmonar agudo vs linfangitis carcinomatosa en ambos lóbulos superiores. Derrame pleural bilateral moderado a severo.